Descripción de hallazgos:
Se obtiene contraste adecuado de al arteria pulmonar y sus ramas. No se observa defecto de llene sugerente de trombo hasta ramas segmentarias. El tronco de la arteria pulmonar se observa de calibre dentro de rangos normales. Cámaras cardiacas de tamaño normal. Relación ventrículo derecho - ventrículo izquierdo menor a 1. Prótesis valvular aórtica. No se observa colecciones en la pared torácica. El árbol tráqueo bronquial principal se observa permeable. Pequeño derrame pleural laminar bilateral y pequeñas opacidades periféricas de los segmentos basales en ambos lóbulos inferiores con aspecto de fenómenos atelectásicos.

Impresión:
Examen negativo para tromboembolismo pulmonar.